TC DE TÓRAX

HALLAZGOS:
Examen limitado por estudio adquirido en espiración y artefacto de movimiento respiratorio. Vía aérea principal permeable. Tubo endotraqueal con extremo distal por sobre el nivel de las clavículas. Focos de condensación y atelectasia parcial de los lóbulos inferiores y del segmento ápico-posterior del lóbulo superior izquierdo. Derrame pleural laminar derecho. Neumotórax laminar izquierdo. Aorta torácica de calibre conservado, elongada, con una placa hipodensa de superficie irregular a nivel del arco, inmediatamente proximal a la emergencia del tronco arterial braquiocefálico. Tronco de la arteria pulmonar de calibre normal. Corazón aumentado de tamaño, con crecimiento de las aurículas. Linfonodos mediastínicos de tamaño conservado. Calcificaciones en arterias coronarias. Signos de revascularización miocárdica. Neumomediastino leve. Catéter yugular derecho con extremo en vena cava superior. Dos tubos de drenaje mediastínico con su extremo distal en la región anterior. Tubo pleural izquierdo con extremo en la región ápico-posterior del espacio pleural. Alambres de estereotomías continuos Enfisema de las partes blandas de la pared torácica a nivel de la línea media.

IMPRESIÓN:
Condensación y atelectasia parcial de los lóbulos inferiores y lóbulo superior izquierdo. Derrame pleural laminar derecho. Mínimo neumotórax izquierdo. Ateromatosis cálcica aórtica y de arterias coronarias, con placas de aspecto vulnerable en el arco aórtico. Neumomediastino y cambios de aspecto post quirúrgico en mediastino y pared torácica. Tubo traqueal en posición alta. Cardiomegalia.